TC de tórax
Antecedentes clínicos: Sospecha de EPOC sobreinfectado, cáncer de páncreas, TBC en la infancia.
Hallazgos: Tráquea permeable. Ocupación de gran parte del lumen del bronquio fuente derecho por contenido hipodenso. Engrosamiento parietal bronquial difuso. Focos de condensación peribroncovasculares en lóbulos inferiores, algo mayor a derecha. Vidrio esmerilado parcheado difuso bilateral, posiblemente hipoventilatorio. Algunos nódulos pulmonares sólidos de distribución aleatoria en los lóbulos superiores de hasta 5 mm. No se observa derrame pleural. Glándula tiroides de densidad heterogénea. Grandes vasos mediastínicos de calibre conservado. Calcificaciones parietales aórticas. Corazón de tamaño normal. Calcificaciones en arterias coronarias. No se observa derrame pericárdico. Pequeña hernia hiatal por deslizamiento. No se observa adenopatías mediastínicas ni hiliares. Linfonodo calcificado paraesofágico derecho inferior. Acuñamiento y aumento de densidad los cuerpos vertebrales T12 y L1. Secuelas de fracturas costales bilaterales. Severa dilatación de la vía biliar intra y extrahepática.
Impresión: Focos de condensación bibasales, con ocupación bronquial derecha por secreciones, considerar aspiración. Pequeños nódulos pulmonares bilaterales, de naturaleza indeterminada. Ateromatosis aortocoronaria. Acuñamientos vertebrales dorsolumbares.